Tomografía computada de tórax
Hallazgos: Árbol tráqueo-bronquial principal permeable. Grandes vasos mediastínicos de trayecto y calibre normal. Tronco de la arteria pulmonar mide 28 mm. Actualmente no se identifica el trombo del arco aórtico, visualizado en examen previo. Defecto de perfusión en rama para el segmento basal lateral del LID y subsegmentario basal posterior que no estaba presente en estudio de agosto. Foco de condensación basal posterior derecha de base pleural, asociada a tracción, engrosamiento pleural adyacente y leve derrame pleural. Pequeña atelectasia en banda a izquierda. Persiste zonas de atrapamiento aéreo en LSD y LII. Nódulos subpleurales a nivel del lóbulo superior derecho, de hasta 5 mm, sin cambios. Adenopatías paratraqueales, paraaorticas e hiliares de hasta 11 mm. Linfonodos periesofágicos, paracardiacos y retrocrurales, aumentados de tamaño.. Persiste aumento de tamaño del corazón a expensas de las cavidades izquierdas. Derrame pericárdico leve.
Impresión diagnóstica: Signos de TEP segmentario. Foco de condensación basal derecho que puede corresponder a hemorragia o infarto. Leve derrame pleural derecho. Adenopatías mediastínicas de leve mayor tamaño que en estudio anterior y que pueden estar en contexto de un síndrome linfoproliferativo. Signos de atrapamiento aéreo sin cambios. Cardiomegalia.